TC de tórax
Hallazgos: Árbol tráqueo-bronquial principal permeable. Pequeño traqueocele en la pared posterolateral derecha de la tráquea proximal. Nódulo de 3 mm en el segmento apical del lobulo superior derecho. Nódulo de 4,5 mm y otro de 2 mm en el segmento basal anterior del lobulo inferior derecho. Pequeñas imágenes aisladas de enfisema centroacinar en el lobulo superior izquierdo. No se observan focos de condensación pulmonar, signos de derrame pleural ni neumotórax. Corazón de tamaño normal. Aorta y vena cava superior permeables. No se observan adenopatías mediastínicas ni derrame pericárdico.
Impresión: Pequeños nódulos pulmonares de naturaleza indeterminada.